TC de tórax

Hallazgos:
Árbol traqueo-bronquial principal permeable. Tapones mucosos hacia los segmentos basales. Discreto engrosamiento de las paredes bronquiales. Opacidades reticulares periféricas asociadas a alguna bronquiectasias por tracción en segmento apical del lóbulo superior derecho, con panalización en este nivel y en el segmento superior y basal del lóbulo inferior derecho. Opacidades en vidrio esmerilado en el segmento apical del lóbulo superior derecho. Leve enfisema paraseptal Leve derrame pleural bilateral, mayor a izquierda que determina atelectasias pasivas hacia los segmentos basales de ambos lóbulos inferiores. Atelectasia subsegmentaria del segmento lingular superior. No se observan nódulos mayores 5 mm. Corazón de tamaño normal. No se observa derrame pericárdico. Grandes vasos mediastínicos de trayecto y calibre normales. Tronco de arteria pulmonar mide 26 mm en su eje transverso. Múltiples adenopatías mediastínicas paratraqueales, paraaórticas, subcarinales e hiliares, el de mayor tamaño hiliar derecho de hasta 17mm en su eje menor. Neumomediastino. Escaso neumotórax izquierdo. Moderado a severo enfisema de las partes blandas torácicas bilaterales con extensión hacia los planos profundos cervicales. Fractura del primer arco costal anterior derecho, levemente desplazada. Fractura segundo arco costal anterior derecho, no desplazada. Fractura del quinto y sexto arco costal posterior derecho. Fractura del decimo arco costal posterior derecho, desplazada y cabalgada. Fractura en dos partes del 1º al 3º arco costal izquierdo, contiguos. Fractura no desplazada y cabalgada del cuarto arco costal anterior izquierdo. Fractura en dos partes del quinto y sexto arco costal izquierdo contiguos. Fractura del séptimo. noveno y doceavo arco costal posterior izquierdo no desplazada. Fractura del decimo arco costal posterior izquierdo desplazada Fractura del onceavo arco costal izquierdo, levemente desplazada y cabalgada. Fractura del tercio distal de la clavícula, levemente desplazada y angulada.

Impresión diagnóstica:
Múltiples fracturas costales bilaterales, algunas de ellas cabalgadas y desplazadas, según lo descrito a izquierda con características de tórax volante. Fractura del tercio distal de la clavícula izquierda, levemente desplazada y angulada. Extenso enfisema de las partes blandas torácicas y cervicales anteriores. Neumomediastino. Escaso neumotórax izquierdo. Derrame pleural bilateral mayor a izquierda, que determina atelectasias pasivas de los segmentos basales. Múltiples adenopatías mediastínicas, que impresionan de aspecto reactivas. Bronquiolectasias por tracción, con algunos componentes de fibrosis. Leve enfisema paraseptal.